Informe de TC de tórax

Descripción de hallazgos:
Árbol traqueo-bronquial principal permeable. No se observan focos de condensación ni nódulos sospechosos. Tenue opacidad en vidrio esmerilado basal posterior derecha sugerente de hipoventilación. No se observa derrame pleural. Corazón de tamaño normal. Superficie pericárdica sin alteraciones. Placas de ateromas calcificadas en arterias coronarias. Grandes vasos mediastínicos de calibre normales. Placas de ateroma calcificadas en aorta. No se observan linfonodos mediastínicos aumentados de tamaño. Fracturas costales antiguas derechas 10-11-12º. Nódulos calcificados en la mama izquierda de 7 mm.

Impresión:
Examen sin evidencia de neumonía. Ateromatosis aórtica y coronaria. Fracturas costales antiguas derechas.